Informe de TC de tórax

Hallazgos:
Adecuada opacificación de la arteria pulmonar y sus ramas, sin evidencia de defectos de llene compatibles con trombos. Tronco de la arteria pulmonar de 35 mm de diámetro. Restantes vasos mediastínicos de calibre normal. Shunt entre rama pulmonar del segmento ápico-posterior del lóbulo superior izquierdo y la aurícula ipsilateral. Corazón aumentado de tamaño, con dilatación de la aurícula y ventrículo derechos. Leve derrame pericárdico. No se observan adenopatías mediastínicas. Moderado derrame pleural derecho, sin signos de loculación. Vía aérea principal permeable. No se identifican lesiones óseas traumáticas ni de aspecto agresivo. Ascitis leve.

Impresión diagnóstica:
Examen sin evidencia de tromboembolismo pulmonar. Shunt entre arteria pulmonar lobar superior izquierda y aurícula ipsilateral. Se asocia a dilatación del tronco de la arteria pulmonar, de la aurícula y ventrículo derechos. Leve derrame pericárdico. Moderado derrame pleural derecho sin signos de loculación. Ascitis leve.